Antecedentes: Leucemia en tratamiento. Inmunosupresión. Dolor abdominal.
Descripción de hallazgos: Tráquea y bronquios permeables, de calibre conservado. Leve engrosamiento bronquial bilateral. No se observan focos de condensación. Opacidades nodulares peribronquiales de contornos irregulares, dos de ellos ubicados en el lado derecho, en el lóbulo superior e inferior, de 9 y 6 mm respectivamente, y otros dos en el pulmón izquierdo, uno en el lóbulo superior y otro en el inferior de 9 y 10 mm. No se observa derrame pleural o engrosamiento. Aorta torácica y arteria pulmonar de calibre conservado. Placas de calcio la pared aórtica. Corazón de tamaño normal. Leve cantidad de líquido pericárdico. No se observan adenopatías hiliares o mediastínicas. Linfonodos cervicales inferiores y axilares normales. Glándula tiroides aumentada levemente volumen con un nódulo de 17 mm en el lóbulo derecho, sin cambios. Estructura ósea sin lesiones destructivas o infiltrativas.
Impresión diagnóstica: Pequeñas opacidades nodulares peribronquiales, no específicas, posiblemente inflamatorias. Nódulo tiroideo derecho sin cambios.